Tomografía computada de tórax

Hallazgos:
Árbol traqueo-bronquial principal permeable. Opacidades lineales, con aspecto de atelectasias subsegmentarias en los segmentos anterior y posterior del LSD, lingular superior e inferior del LSI y basal posterior del LII. No se observan focos de condensación ni nódulos pulmonares mayores 5 mm. Superficies pleurales y pericardio sin alteraciones. Corazón de tamaño normal. Ateromatosis calcificada coronaria, esclerosis cálcica de la válvula aórtica y calcificaciones del anillo mitral. Grandes vasos mediastínicos de trayecto y calibre normales. Ateromatosis calcificada del arco aórtico y aorta descendente. No se observan linfonodos mediastínicos aumentados de tamaño. Esqueleto torácico sin lesiones de aspecto agresivo. Secuelas de fracturas en múltiples arcos costales derechos y en el cuerpo esternal. Marcados cambios degenerativos en la columna dorsal, con acuñamiento anterior del cuerpo vertebral de T7.

Impresión:
Examen sin evidencia de neumonía. Opacidades lineales, con aspecto atelectasias subsegmentarias en los segmentos descritos. Ateromatosis aortocoronaria. Esclerosis cálcica de la válvula aórtica y calcificaciones del anillo mitral. Fracturas antiguas costales derechas y esternal. Acuñamiento anterior del cuerpo vertebral de T7.